Hallazgos: Arbol traqueo-bronquial principal permeable. No se observa focos de condensación. Dos nódulos, ambos de 4 mm en segmento apical de lóbulo superior derecho y en lóbulo medio (imagen 79 y 193). Nódulo completamente calcificado en lóbulo superior derecho compatible con granuloma. Corazón de tamaño normal. No se observa derrame pleural ni pericárdico. Grandes vasos supraaórticos de configuración normal. No se observan linfonodos mediastínicos aumentados de tamaño. Esqueleto óseo torácico sin lesiones traumáticas ni destructivas.
Impresión: Nódulos pulmonares derechos de aspecto inespecífico.